TC de tórax

Descripción de hallazgos:
Árbol traqueo-bronquial principal permeable. Escasas secreciones traqueales en bronquios fuentes. No se observa imágenes de condensación ni nódulos sospechosos. Pequeño nódulo poligonal pericisural derecho, sugerente de linfonodo intrapulmonar (imagen 174). pequeño nódulo calcificado derecho, benigno (imagen 193). Superficies pleurales y pericardio sin alteraciones. Corazón de tamaño normal. Grandes vasos mediastínicos de trayecto y calibre normales. No se observan linfonodos mediastínicos aumentados de tamaño. Escaso tejido tímico de aspecto normal. Esqueleto torácico sin lesiones de aspecto agresivo.

Impresión diagnóstica:
Sin hallazgos de significado patológico.